Descripción de hallazgos:
Adecuado contraste de la arteria pulmonar y sus ramas. Defectos de llenado centrales en la arteria pulmonar derecha, con extensión a ramas lobares, segmentarias y subsegmentarias, compatible con trombos. El tronco de la arteria pulmonar mide 29 mm. Corazón de tamaño normal, no se observa derrame pericárdico. Aorta torácica permeable de calibre normal, con algunas calcificaciones en los velos valvulares. No se identifica derrame pleural ni adenopatías. Leve aumento difuso de tamaño de la glándula tiroides. Vía aérea principal permeable. No se observa focos de condensación ni nódulos de carácter sospechoso. Vidrio esmerilado subpleural en las regiones posteriores de los lóbulos inferiores, posiblemente hipoventilatorio. Ascenso de la cúpula frénica izquierda. Sin lesiones óseas de carácter agresivo. Secuela de fractura de la unión costocondral del sexto arco costal izquierdo.

Impresión:
Tromboembolismo pulmonar central derecho con extensión distal, sin signos de sobrecarga ventricular derecha. Bocio leve.